TOMOGRAFÍA COMPUTADA DE TÓRAX

HALLAZGOS:
Examen técnicamente adecuado, con buena opacificación de la arteria pulmonar y sus ramas. No se observan defectos de llene en el árbol arterial pulmonar compatibles con trombos. Tronco de arteria pulmonar de 27 mm de diámetro. Corazón aumentado de tamaño a expensas de crecimiento biauricular, con relación VD/VI menor a 1. Se observa reflujo del medio de contraste a las venas hepáticas. Aorta de calibre conservado, con ateromatosis del arco aórtico y aorta descendente. No se identifican adenopatías mediastínicas. Árbol traqueo-bronquial principal permeable. Atelectasia del segmento basal posterior del lóbulo inferior izquierdo y banda atelectásica en el segmento basal anterior del lóbulo inferior derecho. No se identifican condensaciones ni nódulos sospechosos de malignidad. Superficies pleurales y pericardio sin alteraciones. Hernia diafragmática posterior derecha. Esqueleto torácico sin lesiones traumáticas ni destructivas. De manera incidental se observa calcificación parietal de la vesícula biliar.

IMPRESIÓN:
Examen negativo para tromboembolismo pulmonar. Cardiomegalia. Ateromatosis aórtica. Atelectasia segmentaria del lóbulo inferior izquierdo y banda atelectásica del lóbulo inferior derecho. Hernia diafragmática posterior derecha. Calcificación parietal de la vesícula biliar.